Hallazgos: Tráquea y árbol bronquial principal permeable. Volúmenes pulmonares disminuidos. Se mantienen las opacidades reticulares subpleurales y en vidrio esmerilado de predominio en lóbulos inferiores y lóbulo medio, además de las bronquiectasias por tracción. No se observan imágenes sugerentes de panalización ni nódulos sospechosos. Ascenso del hemidiafragma derecho. No se observa derrame pleural ni neumotórax. Corazón de tamaño normal. Calcificaciones coronarias. Pericardio sin alteraciones. El tronco de la arteria pulmonar se encuentra dilatado y mide 30 mm. Ateromatosis del arco aórtico, vasos supra-aórticos y aorta descendente. Adenopatías mediatínicas, la mayor a nivel paratraqueal inferior derecho, mide 14 mm en su eje corto, similar a estudio previo. Incurvación escoliótica dorsal alta. Espondilosis dorsal. Hemangioma en el cuerpo vertebral de T5. Pared torácica sin alteraciones.
Impresión: Enfermedad pulmonar difusa con cambios fibróticos, compatible con NSIP fibrosa, estable. Ateromatosis aorto-coronaria.